Informe de TC de tórax
Hallazgos: Árbol traqueo-bronquial principal permeable. Divertículo traqueal con origen en el aspecto postero-lateral derecho de la tráquea, sin signos de complicación. No se observan imágenes de condensación ni nódulos. Superficie pleural y pericardio sin alteraciones. Grandes vasos mediastínicos de calibre y trayecto conservado. Calcificaciones parietales del arco aórtico y vasos supraaórticos. Corazón de tamaño normal. No se observan adenopatías mediastínicas. Esqueleto torácico sin alteraciones traumáticas ni infiltrativas evidentes. Reservorio de quimioterapia en región torácica alta derecha, con extremo distal en vena cava superior. Sutura metálica de anastomosis esófago-enteral amplia.
Impresión: Examen sin evidencias de diseminación torácica. Ateromatosis aórtica.